Tomografía computada de tórax
Hallazgos: Árbol traqueo-bronquial principal permeable. No se observan imágenes de condensación ni nódulos mayores a 4 mm. Superficies pleurales y pericardio sin alteraciones. Corazón de tamaño normal. Grandes vasos mediastínicos de trayecto y calibre normales. No se observan linfonodos mediastínicos aumentados de tamaño. Esqueleto torácico sin evidencia de lesiones traumáticas de aspecto agudo ni lesiones infiltrativas evidentes Pequeño cuerpo óseo corticado de 3 mm en el aspecto postero-lateral izquierdo del cuerpo esternal, a la altura de la segunda escotadura costal, que pudiese reflejar una lesión ósea antigua. Contenido denso gástrico endoluminal, inespecífico. En el seno renal derecho se observan 4 cálculos de hasta 2 mm, no obstructivos.
Impresión: TC de tórax sin evidencia de complicación traumática aguda. Nefrolitiasis derecha, no obstructiva.